TC DE TÓRAX
HALLAZGOS: Árbol tráqueo-bronquial principal permeable. Defecto de llene hipodenso, de predominio central, en el origen de la vena braquiocefálica derecha que se extiende hasta el tercio medio de la vena cava superior, compatible con un trombo parcialmente oclusivo. Nótese en la región central del trombo un “molde” alargado correspondiente a impronta del catéter. No se observan extravasaciones del contraste ni hematoma subclavio. Vena subclavia derecha permeable. Aorta torácica marcadamente elongada y con múltiples placas ateromatosas irregulares, algunas ulceradas y otras calcificadas. Moderado a severo derrame pericárdico. Leve derrame pleural bilateral asociado a bandas atelectásicas en segmentos basales. En la imagen del abdomen superior se ve ascitis. No se observa linfonodos mediastínicos aumentados de tamaño. Corazón de tamaño normal.
IMPRESIÓN DIAGNÓSTICA: Trombosis de vena braquicefálica derecha y vena cava superior, de aspecto no reciente. Severa ateromatosis aórtica. Moderado a severo derrame pericárdico. Leve derrame pleural y ascitis.